TC de tórax
Descripción de hallazgos: Vía aérea principal permeable. Masa sólida peribronquiolar de 30 mm en el segmento ápico-posterior del LSI, homogéneo, de bordes espiculados, con atenuación en vidrio esmerilado periférica. Se asocia banda parenquimatosa retráctiles adyacentes. Opacidades nodulares subsólidas bilaterales, la de mayor tamaño en el segmento apical del lóbulo superior derecho (imagen 57), mide 8 mm. No se observa derrame pleural. Corazón de tamaño normal. No se observa derrame pericárdico. Grandes vasos mediastínicos de calibre normal. Ateromatosis aórtica y de vasos supraaórticos. No se identifica linfonodos aumentados de tamaño. No se observa lesiones óseas destructivas. Focos de enostosis en pedículo izquierdo de T1 y cuerpo vertebral de T2. Lesión lítica de bordes escleróticos en cuerpo vertebral de T4, de aspecto no agresivo. Nódulo con densidad lipídica en partes blandas de la pared torácica posterior. Nódulos tiroideos en el istmo y lóbulo derecho de hasta 14 mm.
Impresión diagnóstica: Masa pulmonar en el LSI de aspecto neoplásico. Nódulos subsólidos bilaterales de hasta 8 mm, indeterminados. Ateromatosis aórtica y de vasos supraaórticos. Nódulos tiroideos.